ANTECEDENTES CLÍNICOS:
Síndrome febril sin foco. Timoma en quimioterapia

HALLAZGOS:
Tráquea y bronquios fuentes permeables. Masa con densidad partes blandas en el mediastino anterior izquierdo, por delante del arco aórtico y del tronco pulmonar, con un fino plano de clivaje con estas estructuras, esta lesión y de 41 x 56 mm en el plano axial, presenta realce heterogéneo con áreas hipodensas posiblemente necróticas, impresiona invadir el parénquima del segmento anterior del lóbulo superior derecho, el que presenta leve engrosamiento septal y algunos pequeños nódulos satélite. Varios nódulos pulmonares bilaterales sólidos de distribución aleatoria, la mayoría peribroncovasculares y algunos endobronquiales, los mayores en el lóbulo inferior derecho, uno de ellos alargado y lobulado de 31 mm, presenta similar comportamiento que la masa mediastínica con el medio contraste. contacta la vena pulmonar inferior derecha. Focos de vidrio esmerilado peribroncovasculares en el lóbulo inferior derecho. No se observa derrame pleural ni nódulos pleurales. Grandes vasos mediastínicos de calibre conservado. Corazón de tamaño normal. No se observa derrame pericárdico. No se observa adenopatías. Reservorio de quimioterapia en región subcutánea anterior derecha pectoral, con extremo de catéter en vena cava superior. Esqueleto torácico sin lesiones traumáticas o destructivas. Nódulos hipodensos de aspecto quístico en el riñón izquierdo de hasta 29 mm. Nódulo tiroideo derecho de 11 mm.

IMPRESIÓN:
Masa mediastínica anterior izquierda según lo descrito, de aspecto neoplásico, concordante con antecedente. Nódulos pulmonares y endobronquiales bilaterales, que pueden corresponder a implantes secundarios. Focos de vidrio esmerilado peribroncovasculares en el lóbulo inferior derecho, que pudieran ser de origen inflamatorio. Nódulo tiroideo derecho.